TC de tórax
Hallazgos: Tráquea y bronquios principales permeables y de calibre conservado. No se observan focos de condensación. Granuloma calcificado en el lóbulo superior izquierdo. En ambos pulmones se observa un fino patrón parenquimatoso de aspecto lineal, reticular, cortical, levemente más destacado en las bases pulmonares, compatible con una enfermedad intersticial. No se observan signos de panalización ni zonas de atrapamiento aéreo. Grandes vasos de configuración y calibre conservado. Corazón de tamaño normal. Leve derrame pericárdico. No se observan linfonodos hiliares o mediastínicos aumentados de tamaño. Esófago de calibre normal. Leve pectus excavatum.
Impresión: Signos de leve enfermedad pulmonar intersticial asociado a colagenopatía. Leve derrame pericárdico.